Hallazgos:
Masa de bordes espiculados, en el segmento póstero-apical del lóbulo superior izquierdo de 37 x 20 mm . Contacta la superficie pleural en una extensión de 3 cm, sin evidencia categórica de invasión de la pared. Nódulo satélite en este mismo lóbulo de 11 mm de diámetro. Nódulo sólido de contornos espiculados en el segmento lateral del lóbulo medio, de 23 x 19 mm, adyacente a una imagen quística de 27 mm con engrosamiento nodular de su pared. Esta lesión amputa un bronquio subsegmentario . En este mismo lóbulo se observa dos nódulos satelites de 10 mm de diámetro y uno mas periférico de 8 mm. Area de atenuación en vidrio esmerilado rodeando la lesion solida y quistica del lóbulo medio. Acentuado enfisema centrolobulillar y paraseptal. No se observa derrame pleural ni derrame pericárdico. No se observa linfonodos mediastínicos mayores de 10 mm. El de mayor tamaño mide 7 mm en el eje menor en ubicación precarinal. Densidades irregulares de aspecto cicatricial en el vértice del lóbulo superior izquierdo. Traquea y bronquios principales permeables. Acumulos de secreciones en bronquios principales y segmentarios. Corazón de tamaño normal. Grandes vasos mediastínicos son de trayecto y calibre conservado. Presenta ateromatosis cálcica aórtica y de arterias coronarias. No se observa nódulos en las glandulas SSRR

Impresión:
Lesiones de aspecto neoplásico en ambos lóbulos superiores, con nódulos satélites en los mismo lóbulos. Enfisema pulmonar acentuado. Ateromatosis aórtica.